INFORME DE TC DE TÓRAX

ANTECEDENTES:
Enfermedad severa de tres vasos. Angina en estudio. DM.

HALLAZGOS:
Tráquea y bronquios permeables. Secreciones traqueobronquiales. No se observan focos de condensación o nódulos sospechosos. No se observa derrame pleural. Aorta torácica y arteria pulmonar de calibre conservado. Escasas placas de calcio en la aorta descendente. En la aorta ascendente no se observan placas cálcicas. Extensas calcificaciones en arterias coronarias. Corazón de tamaño normal. No se observan adenopatías hiliares o mediastínicas. Estructura ósea sin lesiones destructivas o infiltrativas.